Hallazgos: Árbol tráqueo-bronquial principal permeable. Grandes vasos mediastínicos de trayecto y calibre normal. Ateromatosis cálcica del cayado aortico Pulmones bien insuflados. En segmento apical del lóbulo superior derecho se observan atelectasias subsegmentarias asociadas a calcificación, sugerente de proceso cicatricial. Lo mismo se aprecia en el segmento superior del lóbulo inferior derecho, sin calcificaciones. Condensación y áreas de vidrio esmerilado en segmento basal lateral y posterior del lóbulo inferior derecho. Escasas pequeñas áreas en vidrio esmerilado en lóbulo inferior izquierdo. Escasos fenómenos atelectásico basales posteriores izquierdo, probablemente por decúbito. No se observa imágenes de árbol en brote. No se observa derrame pleural. No se observa linfonodos mediastínicos aumentados de tamaño. Corazón de tamaño normal.
Impresión: Condensaciones y áreas de vidrio esmerilado basal derecho que pueden estar en contexto infeccioso, sin poder descartar un tromboembolismo. Atelectasias de aspecto cicatricial del lóbulo superior e inferior izquierdo.